Informe de TC de tórax

Hallazgos:
Corazón y vasos del mediastino de calibre y trayecto normales. No hay adenopatías mediastínicas, alteraciones de las superficies pleurales ni del pericardio. Tráquea y bronquios principales permeables, pulmones insuflados, sin nódulos o masas sospechosas. En el esqueleto torácico no se demostró lesiones destructivas. En el campo pulmonar izquierdo se observan dos nódulos de 4 mm. (Imagen 39, 110) de aspecto indeterminado. En las imágenes a través del abdomen superior muestran conglomerado de adenopatías paraaórticas izquierdas, en forma parcial.

Impresión:
Examen sin evidencia de adenopatías o lesión neoplásica primaria torácica. Pequeños nódulos pulmonares de aspecto indeterminado. Adenopatías retroperitoneales.